Hallazgos: Se identifica un defecto de llene neto en rama segmentaria basal posterior para LID de arteria pulmonar, compatible con tromboembolismo, no visible en estudio previo. Tubo de traqueostomía a 52 mm de la carina. Dos tubos de pleurostomía en el hemitórax derecho, con extremos en la pared lateral del tercio superior y pared posterior del tercio inferior. Neumotórax derecho de leve mayor cuantía respecto a tomografía previa. Engrosamiento difuso lineal de la pleura visceral derecha. Derrame pleural izquierdo loculado de leve menor cuantía, con componente intracisural sin cambios. Hacia lateral se observa una imagen líquida de mayor densidad que impresiona corresponder a contenido hemático, sin cambios. Neumotórax tabicado en el lado izquierdo, de menor cuantía. Corazón de tamaño normal. Derrame pericárdico leve, sin cambios. Neumomediastino residual catéter lateral derecho, en continuidad con el neumotórax de la cavidad pleural derecha. Aumento difuso de la densidad del tejido adiposo mediastínico reflejando cambios inflamatorios, sin evidenciar colecciones delimitadas en este estudio. Catéter venoso derecho subclavio con extremo distal en tronco braquiocefálico, sin cambio de posición. Atelectasia cicatricial, con bronquiectasias del lóbulo medio. Resto del examen sin cambios.
Impresión: Tromboembolismo pulmonar de nivel segmentario a derecha. Empiema izquierdo loculado, con componente hemático. Neumotórax derecho asociado a significativo engrosamiento de la pleura visceral derecha, de leve mayor cuantía que en el estudio anterior. Leve neumomediastino, y cambios inflamatorios difusos mediastino, sin cambios. Hidroneumotórax izquierdo sin cambios.